INFORME DE TC DE TÓRAX
HALLAZGOS: Adecuado contraste de arteria pulmonar y ramas principales. No se observa defectos de llene sugerentes de trombos. El tronco de la arteria pulmonar mide 28 mm. Leve aumento de tamaño de la aurícula derecha. Adecuada relación VD - VI (menor a 1). Aorta torácica permeable, su porción ascendente mide 41 mm. Algunas placas de ateroma parcialmente calcificadas en troncos supraaórticos. Linfonodos mediastínicos de tamaño normal. Persiste el extenso compromiso pulmonar bilateral difuso, caracterizado por enfisema centrolobulillar y opacidades en vidrio esmerilado, a lo que se han agregado opacidades de relleno alveolar multifocales bilaterales de predominio periférico. Se ha hecho evidente engrosamiento septal y del intersticio axial, especialmente en los lóbulos inferiores y lóbulo medio. Ha aparecido leve derrame pleural bilateral. No se observa neumotórax. Focos escleróticos en arcos costales bilaterales, esternón y algunos cuerpos vertebrales dorsales. Material de sutura en la periferia del pulmón derecho.
IMPRESIÓN: Examen sin evidencias de tromboembolismo pulmonar. Extenso compromiso pulmonar bilateral con aparición de focos de relleno alveolar multifocales. Considerar entre los diagnósticos diferenciales progresión de cuadro de base v/s compromiso infeccioso. Leve derrame pleural bilateral. Enfisema pulmonar. Dilatación de aorta ascendente y de aurícula derecha. Focos escleróticos óseos múltiples, sugerentes de implantes secundarios.